Descripción de hallazgos: Examen con adecuado contraste de la arteria pulmonar y sus ramas, no identificado defectos de llene compatibles con trombos. El tronco de la arteria pulmonar mide 36 mm. Corazón globalmente aumentado de tamaño. Reflujo de contaste a venas hepaticas. Aorta de trayecto y calibre normal, con calcificaciones parietales en cayado aórtico. Árbol tráqueo-bronquial principal permeable. Pulmones hipoinsuflados, de valoración limitada por artefacto de movimiento, engrosamiento septal y de insterticio axial bilateral. No se observa neumotórax. Linfonodos mediastínicos aumentados de tamaño hasta 11 mm. , no confluentes. Leve derrame pericardico.
Impresión diagnóstica: Examen sin signos de tromboembolismo pulmonar actual. Edema pulmonar cardiogenico. Insuficiencia tricuspidea. Leve derrame pleural bilateral. Leve derrame pericárdico.